Hallazgos: Árbol traqueobronquial principal permeable. Múltiples nódulos centrolobulillares con distribución árbol en brote, con leve predominio periférico y gradiente ápico basal, que en el lóbulo inferior izquierdo confluyen hasta constituir una condensación. Superficies pleurales y pericardio sin alteraciones. Corazón de tamaño normal. Grandes vasos mediastínicos de trayecto y calibre normales. Adenopatía paratraqueal inferior derecha de 10 mm. Resto de los linfonodos mediastínicos prominentes.. No se aprecia lesiones óseas traumáticas ni destructivas.
Impresión diagnóstica: Micronodulos centrilobulillares de distribución difusa, que dentro de sus diagnósticos diferenciales se debe considerar posible causa infecciosa. Adenopatía paratraqueal inferior. No se identifican signos sugerentes de enfermedad pulmonar difusa.